HALLAZGOS: Artefacto de movimiento. Vía aérea principal permeable. Disminución de calibre de la traquea en la región infracricoidea con diámetro de 11 x 0.6 cm relacionado a un aumento difuso del tamaño de la tiroides que rodea la traquea a este nivel. No se observa focos de condensación. Atelectasias subsegmentarias en lóbulo medio, língula y lóbulos inferiores. Nódulos pulmonares bilaterales, el mayor de 7 mm en el segmento basal anterior del lóbulo inferior derecho. No se observa derrame pleural ni neumotórax. Grandes vasos mediastínicos de calibre conservado, con algunas placas de ateroma parcialmente calcificadas en aorta y troncos supraaórticos. Corazón aumentado de tamaño, con crecimiento de la aurícula izquierda. Calcificaciones en arterias coronarias. No se observa linfonodos mediastínicos mayores de 10 mm.
IMPRESIÓN DIAGNÓSTICA: Bocio difuso asociado a estenosis traqueal. Nódulos pulmonares bilaterales de naturaleza indeterminada. Cardiomegalia con crecimiento de aurícula izquierda. Ateromatosis cálcica aórtica y de arterias coronarias.